Hallazgos: Examen técnicamente adecuado, con buena opacificación de la arteria pulmonar y sus ramas. No se observan defectos de llene en el árbol arterial pulmonar que sugieran trombos. Tronco de la arteria pulmonar de 24 mm de diámetro. Cámaras cardiacas de tamaño conservado, con relación VD/VI < 1. Grandes vasos mediastínicos de trayecto conservado. Ateromatosis cálcica aórtica. Adenopatía supraclavicular derecha de hasta 10 mm, adenopatías paratraqueales derechas inferiores, subcarinales y conglomerado de adenopatías paratraqueales superiores izquierdas de hasta 32 mm. Adenopatías hiliares izquierdas. Superficies pleurales y pericardio sin alteraciones. Árbol traqueo-bronquial principal permeable. No se observan imágenes de condensación ni nódulos. Imagen quística aérea de 12 mm en el segmento apical del lóbulo superior derecho. Opacidades pulmonares reticulares posteriores periféricas bilaterales que pueden corresponder a hipoinsuflación. Esqueleto torácico sin lesiones. Pequeña lesión en sacabocado en la cabeza humeral derecha.
Impresión: Examen sin evidencias de tromboembolismo pulmonar. Adenopatías mediastínicas e hiliares.